Hallazgos: Raíz aortica, aorta ascendente, arco aortico y aorta descendente de calibre y trayecto normales, sin engrosamientos parietales, flap de disección, úlceras ni hematomas intramurales. Escasas placas parietales calcificadas. Tronco de la arteria pulmonar de 30 mm de diámetro. Cámaras cardiacas de tamaño conservado, con relación VD/VI < 1. Calcificaciones coronarias. No se observa adenopatías mediastínicas. Superficies pleurales y pericardio sin alteraciones. No se demuestra derrame pleural. Árbol traqueo-bronquial principal permeable. Opacidades reticulares periféricas bibasales. Atelectasias subsegmentarias bibasales. No se aprecian imágenes de condensación. Nódulo sólido de 7 mm en el segmento anterior del LSD (imagen 90 serie 3). Esqueleto torácico sin lesiones traumáticas ni infiltrativas evidentes. Dilatación de la via biliar extrahepática, sin un factor obstructivo evidente.
Impresión: Ateromatosis aorto-coronaria. Nódulo pulmonar derecho, de naturaleza indeterminada.